TC de tórax

Hallazgos:
Examen técnicamente adecuado, con buena opacificación de la arteria pulmonar y sus ramas. No se observan defectos de llene en el árbol arterial pulmonar compatibles con trombos. Tronco de la arteria pulmonar de 28 mm de diámetro. Cámaras cardiacas de tamaño conservado, con relación VD/VI < 1. Calcificaciones de arterias coronarias. Grandes vasos mediastínicos sin alteraciones. Vía aérea principal permeable. Traqueostomía, con extremo distal a 43 mm de la carina. Foco de condensación - atelectasia basal posterior izquierdo. Atelectasias subsegmentarias basales derechas y lingular superior. Pequeño nódulo poligonal adyacente a la cisura menor, con aspecto de linfonodo intrapulmonar, sin cambios. No se observa nódulos de carácter sospechoso. Leve enfisema pulmonar, sin cambios. No se observa derrame pleural ni pericárdico. Hernia hiatal por deslizamiento, con fondo gástrico ascendido al tórax. Sonda enteral. No se observa adenopatías mediastínicas. No se observa lesiones óseas infiltrativas.

Impresión:
Examen sin evidencias de tromboembolismo pulmonar. Foco de condensación de aspecto atelectásico basal posterior izquierdo. Leve enfisema pulmonar. Hernia hiatal por deslizamiento.